TOMOGRAFÍA COMPUTADA DE TÓRAX
HALLAZGOS: Vía aérea principal permeable. Leve dilatación bronquial cilíndrica bilateral, mayor en lóbulos superiores. Impactaciones mucosas de la vía aérea distal. No se observa focos de condensación. Han aparecido focos de vidrio esmerilado peribroncovasculares y periféricos en los lóbulos superiores y lóbulo medio, el de mayor tamaño peribroncovascular del lóbulo superior derecho en el segmento apical, con leve engrosamiento septal, constituyendo un patrón "en empedrado" Cisura incompleta en el lóbulo superior izquierdo accesoria. Pequeñas opacidades de relleno alveolar nodulares periféricas en el segmento lateral del lóbulo medio. Atelectasia parcial de aspecto crónico de la língula. Atelectasia parcial de los lóbulos inferiores. Derrame pleural bilateral moderado, con densidad de agua y sin signos de loculación, mayor cuantía en examen previo. Grandes vasos mediastínicos permeables y de calibre conservado. Corazón de tamaño normal, no se observa derrame pericárdico. Adenopatías mediastínicas paratraqueales superiores e inferiores derechas de hasta un 11 mm. Sin lesiones óseas de carácter agresivo. Catéter subclavio izquierdo con extremo distal en vena cava superior.
IMPRESIÓN: Focos de vidrio esmerilado bilaterales y pequeñas imágenes de relleno alveolar en el lóbulo medio, que pueden ser de origen inflamatorio. Derrame pleural bilateral moderado, mayor que en examen previo. Pequeñas adenopatías mediastínicas derechas.